Informe de TC de tórax
Hallazgos: Fractura de la séptima, octava, novena, décima y undécima costilla izquierda. Pequeña imagen de laceración pulmonar en el segmento basal antero-medial del lóbulo inferior izquierdo. Derrame pleural izquierdo de leve cuantía en el seno costofrénico posterior. Pequeño neumotórax apical izquierdo. Drenaje pleural izquierdo con su extremo distal en el tercio superior del hemitórax. Pulmón derecho sin alteraciones significativas. El árbol tráqueo bronquial principal se observa permeable. Las estructuras vasculares mediastínicas no presentan alteraciones. Corazón de tamaño normal.